INFORME DE TC DE TÓRAX
DESCRIPCIÓN DE HALLAZGOS: Tráquea y bronquios principales permeables. Micronódulos subpleurales en el segmento basal lateral del lóbulo inferior izquierdo, sin cambios. No han aparecido nódulos sospechosos ni condensaciones. Superficies pleurales sin alteraciones. Grandes vasos mediastínicos de trayecto y calibre normal. Leve ateromatosis aórtica. Defecto de llenado central en la rama de la arteria pulmonar hacia el lóbulo medio. Corazón de tamaño normal. Relación VD VI menor a 1. Tenues calcificaciones coronarias Pericardio fino. No se observan linfonodos mayores de 10 mm. Esqueleto tóracico sin lesiones traumáticas ni destructivas. Cambios degenerativos de la columna tóracolumbar. Hernia hiatal por deslizamiento y hernias diafragmáticas posteriores con contenido adiposo, sin cambios. Nódulo tiroideo izquierdo de 6 mm.
IMPRESIÓN DIAGNÓSTICA: Sin evidencia de diseminación torácica. Tromboembolia pulmonar segmentaria, sin signos de sobrecarga derecha. Leve ateromatosis aortocoronaria. Nódulo tiroideo.